HALLAZGOS:
Se logra opacificación de la arteria pulmonar hasta sus ramas segmentarias. No se observan defectos de llene en el árbol arterial pulmonar evaluable compatibles con trombos. Tronco de la arteria pulmonar de calibre normal, mide 23 mm de diámetro. Cámaras cardiacas de tamaño conservado, con relación VD/VI < 1. Grandes vasos permeables y de calibre normal. Mínima ateromatosis aórtica No se observan linfonodos mediastínicos aumentados de tamaño. Pericardio sin alteraciones. Árbol traqueo-bronquial principal permeable. Pulmones poco insuflados, sin focos de condensación. Se ha agregado leve derrame pleural bilateral, con atelectasia parcial de ambos lóbulos inferiores y bandas en lóbulo superior derecho, lóbulo medio y língula. Pequeño nódulo pulmonar sólido de 4 mm, en el segmento anterior del LSI, sin cambios. Esqueleto torácico sin lesiones destructivas evidentes. Puente óseo entre primer y segundo arcos costales derechos. Resto sin cambios.

IMPRESIÓN:
Estudio sin evidencia de tromboembolismo pulmonar. Leve derrame pleural bilateral, con atelectasias parciales de ambos lóbulos inferiores. Nódulo pulmonar izquierdo, sin cambios. Ateromatosis aórtica.